Informe de TC de tórax
Hallazgos: Árbol traqueo-bronquial principal permeable. La masa del lóbulo medio ha aumentado de tamaño, mide 43 mm en su diámetro máximo (previamente medía 41 mm). La masa del segmento basal medial del lóbulo inferior derecho, también ha aumentado de tamaño, actualmente mide 42 mm (en examen previo 35 mm). Enfisema centro lobular y paraseptal. Las restantes lesiones quísticas y de aspecto cicatricial bilaterales no presentan cambios. No se observa derrame pleural. Corazón de tamaño normal. Pericardio sin alteraciones. Grandes vasos mediastínicos de trayecto y calibre normal. El tronco de la arteria pulmonar mide 27 mm. No se observan linfonodos mediastínicos aumentados de tamaño. El esófago se encuentra dilatado, con contenido en su interior Espondilosis dorsal. No se observan lesiones óseas agresivas.
Impresión: Control de cáncer pulmonar. Aumento de tamaño de las masas del lóbulo medio y del lóbulo inferior derecho. Moderado enfisema centro lobular y paraseptal.